TC DE TÓRAX
HALLAZGOS: Árbol traqueo-bronquial principal permeable. No se observan imágenes de condensación. Atelectasias subsegmentarias bibasales. Nódulo pulmonar de 4 mm en segmento lateral del lóbulo medio. No se observa derrame pleural. Fina calcificación lineal basal lateral derecha. Corazón de tamaño normal. Fina calcificación pericárdica lateral izquierda. El tronco de la arteria pulmonar mide 39 mm y se asocia a dilatación de las arterias pulmonares principales. Vena cava superior izquierda persistente drenando el seno coronario, con un fino tronco venoso braquiocefálico izquierdo, en este estudio no contrastado. Calcificaciones parietales en aorta y coronarias. No se observan linfonodos mediastínicos aumentados de tamaño. Fracturas costales derechas de aspecto antiguo.
IMPRESIÓN: Pequeño nódulo pulmonar en el lóbulo medio de aspecto indeterminado. Signos de hipertensión pulmonar. Vena cava superior izquierda persistente. Ateromatosis cálcica aortocoronaria.